Descripción de hallazgos: Tráquea y vía aérea principal permeable, de calibre normal. Nódulo pulmonar de 4 mm en el segmento apical del lóbulo superior derecho. Nódulo de 4 mm en el segmento anterior del lóbulo superior. Nódulo de 5 mm en el mismo segmento. Nódulo de 4 mm en el segmento lateral del lóbulo medio. Nódulo de 2 mm en el segmento lingular superior, sin cambios. Nódulo de 3 mm en el segmento anterior del lóbulo superior izquierdo, sin cambios. Fina línea atelectásica basal posterior y lateral izquierda. Corazón de tamaño normal. No se observan adenopatías mediastínicas. Grandes vasos mediastinicos sin alteraciones. No se observan defectos de llenado del árbol arterial pulmonar sugerentes de tromboembolismo. No hay derrame pericárdico.
Impresión: Control de nódulos pulmonares, sin cambios en relación a control previo. Han desaparecido los signos de enfermedad pulmonar intersticial en ambas bases.